TOMOGRAFÍA COMPUTADA DE TÓRAX
HALLAZGOS: Árbol traqueo-bronquial principal permeable. Pequeño traqueocele posterolateral derecho. No observo imágenes de condensación ni nódulos pulmonares. Superficies pleurales y pericardio sin alteraciones. Corazón de tamaño normal. Grandes vasos mediastínicos de calibre conservado. Reservorio de quimioterapia pectoral derecho con extremo distal del catéter en vena cava superior. No se observan adenopatías. Esqueleto torácico sin lesiones de aspecto agresivo.
IMPRESIÓN: Examen sin evidencias de diseminación torácica.